TC de tórax

Descripción de hallazgos:
Árbol traqueo-bronquial principal permeable. Enfisema paraseptal y centrolobulillar bilateral, de predominio en lóbulos superiores, asociado a algunas bulas apicales de hasta 51 mm. Opacidad focal de 9 mm en el segmento apical del del lóbulo superior derecho de contorno irregular y con calcificaciones en su espesor, de aspecto cicactricial. En el segmento posterior del lóbulo superior derecho se observa otra opacidad focal de 5 mm de diámetro, de contorno irregular, sin calcificaciones. No observo imágenes de condensación. Superficies pleurales lisas. Corazón de tamaño normal. Pericardio sin alteraciones. Grandes vasos mediastínicos de trayecto y calibre normales. El tronco de la arteria pulmonar mide 23 mm. No se observan linfonodos mediastínicos aumentados de tamaño. Esqueleto torácico sin lesiones. Incidentalmente, se aprecian múltiples lesiones hipodensas de aspecto quístico en el hígado.

Impresión diagnóstica:
Moderado enfisema pulmonar. Opacidad de aspecto cicatricial en el lóbulo superior derecho y otra de naturaleza indeterminada.